Hallazgos: Árbol traqueo-bronquial principal permeable. Pulmones adecuadamente insuflados, sin imágenes de condensación ni nódulos. Superficies pleurales y pericardio sin alteraciones. Corazón de tamaño normal. Aumento del calibre del tronco de la arteria pulmonar, mide 31 mm de diámetro transverso. Resto de grandes vasos mediastínicos de trayecto y calibre normales. Leve ateromatosis cálcica aórtica. No se observa linfonodos mediastínicos aumentados de tamaño. Espondilosis dorsal. No se observa lesiones óseas destructivas.
Impresión: Leve dilatación del tronco arterial pulmonar. Ateromatosis aórtica.